Descripción de hallazgos: Tráquea y bronquios principales permeables. Nódulos pulmonares de hasta 3 mm descritos previamente, a derecha en los segmentos apical, posterior, del lóbulo superior, segmentos superior y basal del inferior del mismo lado, se mantienen sin cambios. No han aparecido nuevas lesiones nodulares de aspecto sospechoso. No se observa condensación ni derrame pleural. Grandes vasos mediastínicos de trayecto y calibre normales. Placas de ateromas calcificadas en la aorta. Corazón de tamaño normal. Pericardio sin alteraciones. Estabilidad de la adenopatía subaórtica que mantiene un diámetro de 10 mm y de la epipericárdica de 8 mm. Algunos linfonodos calcificados en hilio derecho. No han aparecido otros linfonodos mayores de 10 mm. Esqueleto torácico sin lesiones infiltrativas evidentes. Tornillos metálicos en la cabeza humeral derecha. Pequeña hernia de Bochdalek posteromedial derecha. Tiroides aumentada de tamaño. Lesión hipodensa del lóbulo izquierdo descrita previamente, no caracterizable en este estudio. Calcificación en espesor del tejido mamario izquierdo.
Impresión: Pequeños nódulos pulmonares bilaterales sin cambios. Ganglio subaórtico y pericárdico levemente aumentados de tamaño, también sin variaciones.